Informe de TC de tórax
Descripción de hallazgos: Árbol tráqueo-bronquial principal permeable. Atelectasias subsegmentarias basales bilaterales. Enfisema pulmonar leve, centrolobulillar de predominio en lóbulos superiores. No se identifica imágenes de condensación ni nódulos sospechosos. Superficies pleurales y pericardio sin alteraciones. Corazón de tamaño normal. Calcificaciones en las arterias coronarias. Origen común de la arteria carótida común izquierda, con el tronco arterial braquiocefálico derecho. Calcificaciones parietales aórticas y de la arteria subclavia izquierda. No se observa linfonodos mediastínicos aumentados de tamaño. Esqueleto torácico sin lesiones traumáticas ni infiltrativas evidentes. Nódulos tiroideos. Nódulo dermoepidérmico con densidad de partes blandas infraclavicular derecho.
Impresión: Examen sin evidencia de diseminación torácica. Atelectasias subsegmentarias basales. Nódulos tiroideos.